TC de tórax
Descripción de hallazgos: Cánula de traqueostomía en posición adecuada. Línea venosa en vena cava superior. Sonda enteral avanzada hasta estómago. Árbol traqueo bronquial principal permeable. Derrame pleural bilateral de leve a moderada cuantía. Enfisema pulmonar extenso. Nódulo periférico de 9 mm de diámetro en el segmento basal antero medial del lóbulo inferior izquierdo. No se observa focos de condensación pulmonar. No se observa linfonodos mediastínicos aumentados de tamaño. Calcificaciones parietales aórticas. Cámaras cardíacas de tamaño normal. Aplastamiento de tres vértebras dorsales.
Impresión: Enfisema pulmonar. Nódulo de naturaleza indeterminada en el lóbulo inferior izquierdo. Ateromatosis cálcica aórtica. Derrame pleural bilateral de leve a moderada cuantía. Aplastamiento de vértebras dorsales.